Tomografía computada de tórax

Hallazgos:
Árbol traqueo-bronquial principal permeable. No se observa imágenes de condensación ni nódulos sospechosos. Superficies pleurales y pericardio sin alteraciones. Corazón de tamaño normal. Calcificaciones en vasos coronarios. Grandes vasos mediastínicos de trayecto y calibre normales. Placas calcificadas aórticas y en arteria subclavia izquierda. No se observan linfonodos mediastínicos ni axilares aumentados de tamaño. Linfonodos epicárdico de 7 mm y retrocrural izquierdo de 6 mm.. Esqueleto torácico sin lesiones traumáticas ni infiltrativas evidentes. Cambios degenerativos en columna dorsal. Masa renal izquierda de aspecto neoplásico ya conocido.

Impresión:
Adenopatía retrocrural izquierda y epipericárdica, indeterminados. Ateromatosis aorto-coronaria.